HALLAZGOS:
Árbol traqueo-bronquial principal permeable, con tapones mucosos hacia los bronquios subsegmentarios y discreto engrosamiento de las paredes bronquiales. Bronquiectasias cilíndricas y varicosas bilaterales, que predominan hacia los segmentos basales del lóbulo inferior izquierdo, língula y lóbulo medio, algunas con contenido hipodenso. No se observa focos de condensación ni nódulos pulmonares de carácter sospechoso. Opacidades nodulares centrolobulillares en el segmento posterior del lóbulo superior derecho de mayor extensión, también se observan en el lóbulo medio. Prácticamente han desaparecido las opacidades centrolobulillares del pulmón izquierdo. Superficies pleurales y pericárdica sin alteraciones. Corazón de tamaño normal. Grandes vasos mediastínicos de calibre y trayecto normales. No se observan linfonodos mediastínicos aumentados de tamaño. Esqueleto torácico sin lesiones traumáticas ni infiltrativas evidentes.

IMPRESIÓN DIAGNÓSTICA:
Bronquiectasias bilaterales y signos inflamatorios de la vía aérea pequeña a derecha.